HALLAZGOS:
Examen técnicamente adecuado, con buena opacificación de la arteria pulmonar y sus ramas. Pequeños defectos de llene para una rama subsegmentaria basal posterior del lóbulo inferior derecho y para la rama segmentarias basal posterior izquierda, sin determinar dilatación vascular categórica. Tronco de la arteria pulmonar de 27 mm de diámetro. Cámaras cardiacas de tamaño conservado, con relación VD/VI < 1. Grandes vasos mediastínicos sin alteraciones. No se observan linfonodos mediastínicos aumentados de tamaño. Superficies pleurales y pericardio sin alteraciones. Árbol traqueo-bronquial principal permeable. Pulmones sin imágenes de condensación ni nódulos sospechosos. Banda atelectásica basal posterior izquierda. Esqueleto torácico sin lesiones óseas traumáticas ni infiltrativas evidentes.

IMPRESIÓN:
Tromboembolismo pulmonar de rama segmentaria y subsegmentaria bilaterales, sin signos de sobrecarga ventricular derecha.